Hallazgos: Árbol tráqueo-bronquial principal permeable. Grandes vasos mediastínicos de trayecto y calibre normal. Pequeño nódulo de 2 mm en el lobulo superior derecho, sin cambios. No se observa derrame pleural. No se observa linfonodos mediastínicos aumentados de tamaño. Corazón de tamaño normal. No se observan lesiones óseas del esqueleto torácico
Impresión diagnóstica: Pequeño nódulo pulmonar con criterio de benignidad (estable en tamaño mas de dos años).